TC DE TÓRAX
HALLAZGOS: Examen confirma la presencia de una masa con densidad de partes blandas, de forma irregular, bien delimitada, que mide 5 x 2.4 cm, ubicada en la región prevascular. Linfonodos mediastínicos levemente aumentados de tamaño, en la región prevascular, paratraqueal inferior, y traqueo bronquial izquierdo, de hasta 8 mm. Aorta torácica de calibre normal, elongada y tortuosa. Arteria pulmonar de calibre normal. Corazón de tamaño conservado. No hay derrame pleural, ni pericárdico. La tráquea y los bronquios principales se advierten permeables, sin lesiones endoluminales ni evidencias de bronquiectasias. Pulmones bien expandidos, sin demostrar imágenes de condensación, escasas áreas de enfisema pulmonar. En los cortes abdominales se advierte disminución de la atenuación del hígado, el cual presenta una lesión hipodensa.
IMPRESIÓN: Masa del mediastino anterior, plantea como primera probabilidad diagnóstico un timoma. Adenopatías mediastínicas. Esteatosis hepática, imagen hepática focal hipodensa sugerente de un quiste.